Hallazgos: Árbol traqueo-bronquial principal permeable. Focos de condensación parcheados y confluentes en ambos lóbulos inferiores y en el segmento lingular inferior, asociadas a atelectasias subsegmentarias bibasales. Quiste pulmonar de pared fina en segmento apical de lóbulo superior derecho. Superficies pleurales y pericardio sin alteraciones. Corazón de tamaño normal. Grandes vasos mediastínicos de trayecto y calibre normales. No se observan linfonodos mediastínicos aumentados de tamaño. Esqueleto torácico sin lesiones traumáticas ni infiltrativas evidentes.
Impresión: Focos de condensación de ambos pulmones que pueden estar en un contexto inflamatorio - Infeccioso.